INFORME DE TC DE TÓRAX

HALLAZGOS:
Árbol traqueobronquial principal permeable. Parénquima pulmonar sin imágenes de condensación ni nódulos sospechosos. Algunos nódulos calcificados, menores a 4 mm, de aspecto benigno. Superficies pleurales y pericardio sin alteraciones. Corazón de tamaño normal. Grandes vasos mediastínicos de trayecto y calibre normales. No se observa linfonodos mediastínicos aumentados de tamaño. No se aprecia lesiones óseas traumáticas ni destructivas. Foco de aumento de densidad en cuerpo vertebral de T5 de contorno bien delimitado, sin compromiso cortical.

IMPRESIÓN:
Foco de esclerosis ósea en cuerpo vertebral de T5 de etiología indeterminada